Informe de TC de tórax
Hallazgos: S e logra decuado contraste de la arteria pulmonar y sus ramas, no identificando defectos de llene sugerentes de trombos. El tronco de la arteria pulmonar mide 31 mm. Corazón de tamaño normal. Relación VD/VI menor a uno. Aorta de trayecto y calibre normal. Árbol tráqueo-bronquial principal permeable. No se identifican focos de condensación. Nódulo de 4 mm en el segmento apical del LSD. Nódulo de 6 mm paracisural lóbulo medio. Finas bandas atelectásicas subpleurales bibasasales, probablemente en el contexto de fenómenos de hipoventilación. No se observa derrame pleural ni neumotórax. Linfonodos mediastínicos de hasta 9 mm en región paratraqueal inferior derecha. Corazón de tamaño normal.
Impresión: Examen sin evidencia de tromboembolismo pulmonar. Nódulos pulmonares derechos de aspecto indeterminado.